Informe de TC de tórax

Antecedentes clínicos de sarcoma retroperitoneal operado con compromiso diafragmático. Se dispone de tomografía computada del 28 de junio del 2018 para comparar. Hallazgos. Tráquea y bronquios de calibre normal, permeables. No se han agregado lesiones nodulares pulmonares ni áreas de condensación. Progresión del derrame pleural izquierdo, de cuantía moderada, con densidad líquido. Corazón de tamaño normal. Arteria pulmonar de calibre conservado. Aorta de calibre y trayecto normales, con placas de ateroma calcificadas en las paredes, sin cambios. No se identifica adenopatías mediastínicas ni axilares. Nódulo tiroideo derecho sin variación de tamaño que mide 13 mm. No se han agregado lesiones óseas.

Impresión:
Aumento del derrame pleural izquierdo. Resto del examen sin variación.